Tomografía computada de tórax

Hallazgos:
Árbol traqueo-bronquial principal permeable. Atelectasia cicatricial casi completa del lóbulo superior derecho, bronquiectasias. Atelectasia parcial del lóbulo superior izquierdo, gruesa banda atelectasica lingular asociada a bronquiectasias y calcificaciones, de aspecto residual. Enfermedad pulmonar difusa con elementos fibróticos caracterizada por opacidades reticulares bilaterales, focos de fibrosis parcheada, de predominio cortical. Los cortes en espiración demuestran atrapamiento aéreo principalmente la regiones superiores. Superficies pleurales y pericardio sin alteraciones. Corazón de tamaño aumentado. Grandes vasos mediastínicos de trayecto y calibre normales. No se observan linfonodos mediastínicos aumentados de tamaño. Esqueleto torácico sin lesiones traumáticas ni infiltrativas evidentes.

Impresión:
Cambios cicatriciales en los lóbulos superiores, mayores a derecha, que impresiona secundarios a TBC. Signos de atrapamiento aéreo Enfermedad pulmonar difusa fibrosante con patrón de UIP.